TOMOGRAFÍA COMPUTADA DE TÓRAX
DESCRIPCIÓN DE HALLAZGOS: Arbol tráqueo-bronquial permeable. Nódulo de 10. mm, de bordes bien definidos, lobulado, homogéneo, ubicado en el LSD (imagen 42) Atelectasia subsegmentaria del lóbulo medio derecho. Superficies pleurales y pericardio sin alteraciones. Corazón de tamaño normal. Grandes vasos mediastínicos de trayecto y calibre normal. No se observan linfonodos mediastínicos aumentados de tamaño. Hernia hiatal por deslizamiento. Hemangioma de vértebra T12. Espondilosis dorsal moderada.
IMPRESIÓN DIAGNÓSTICA: Nódulo pulmonar derecho que podría corresponder a una lesión secundaria. Hernia hiatal. Espondilosis dorsal.